Informe de TC de tórax
Descripción de hallazgos: Insuflación pulmonar adecuada. Nódulo con atenuación en vidrio esmerilado de 6 mm. de diámetro en el segmento basal posterior del lóbulo inferior derecho. Nódulo de 5 mm. de diámetro en el segmento superior del lóbulo inferior derecho. Arbol tráqueo bronquial principal permeable. Estructuras vasculares mediastínicas sin alteraciones. No se observan linfonodos mediastínicos aumentados de tamaño. Remanente tímico en mediastino anterior, normal para la edad de la paciente. No observo derrame pleural. Silueta cardíaca de tamaño dentro de rangos normales. No se observa lesiones en el esqueleto visible. Grandes vasos mediastínicos sin alteraciones.
Impresión diagnóstica: Pequeños nódulos pulmonares de naturaleza indeterminada en los segmentos mencionados. /addendum 4/28/2010 Addendum escrito por: dr [NOMBRE] Addendum: El nódulo 6 mm. de diámetro en el segmento basal posterior del lóbulo inferior se encuentra ubicado al lado izquierdo.